Informe de TC de tórax

Hallazgos:
Adecuado contraste de la arteria pulmonar y sus ramas. No se observa defectos de llene sugerentes de trombos. Dilatación de la arteria pulmonar y sus ramas, el tronco mide 30 mm. Dilatación de las cámaras cardíacas derechas, la pared lateral ventricular derecha mide 3,4 mm. No se observa trombos intracavitarios ni derrame pericárdico. Calcificaciones en arterias coronarias. Aorta torácica de calibre conservado, con placas de ateroma parcialmente calcificadas parietales. No se observa derrame pleural. Linfonodos mediastínicos paraaórticos, subaórticos, paratraqueales superiores e inferiores e hiliares bilaterales aumentados de tamaño hasta 21 mm. Vía aérea principal permeable, con algunas secreciones en el lumen de la tráquea y bronquios fuentes. Persiste extenso compromiso fibrosante pulmonar ya conocido, sin cambios significativos. Vidrio esmerilado difuso en el lóbulo superior derecho, que estaba presente en el scanner previo y que no ha variado significativamente, por lo que probablemente corresponda a fibrosis fina y no a foco inflamatorio sobreagregado. No han aparecido focos de condensación ni nuevas áreas de vidrio esmerilado. Esqueleto torácico sin lesiones destructivas.

Impresión diagnóstica:
Sin evidencias de tromboembolismo pulmonar. Signos de hipertensión pulmonar. Resto del examen sin cambios significativos.